HALLAZGOS:
Artefacto por movimiento respiratorio. Pulmones hipoinsuflados. Vía aérea principal permeable. Traqueostomía bien posicionada, a 7 cm de la carina. Atelectasia parcial del lóbulo inferior derecho y atelectasias subsegmentarias del lóbulo inferior izquierdo. No se observa focos de condensación ni nódulos sospechosos. Derrame pleural laminar bilateral. Grandes vasos mediastínicos permeables. Tronco de la arteria pulmonar aumentado de calibre hasta 32 mm. Corazón de tamaño normal. Leve derrame pericárdico. Linfonodos mediastínicos de tamaño normal. Tiroides heterogénea, con nódulos hipodensos bilaterales. Sonda enteral avanzada a estómago. Catéter central subclavio izquierdo con extremo distal en vena cava superior. Esqueleto torácico sin lesiones infiltrativas ni destructivas.

IMPRESIÓN:
Atelectasias bibasales. Derrame pleural laminar bilateral y leve derrame pericárdico. Dilatación del tronco arterial pulmonar.